Tomografía computada de tórax
Antecedentes: Etapificación de probable neoplasia. Evaluación de compromiso mediastínico y pleural. Se compara con tomografía del 20 de octubre 2020 y 27 de noviembre del 2019.
Hallazgos: En el lóbulo inferior izquierdo se observa aumento de las opacidades pulmonares de relleno alveolar y vidrio esmerilado lo que supone un compromiso inflamatorio - Infeccioso La lesión nodular periférica del lóbulo superior izquierdo persiste sin cambios significativos. Esta se apoya sobre la superficie pleural, su densidad es heterogénea y no presenta signos sugerentes de invasión parietal. El tejido adiposo extrapleural está bien definido. Enfisema y fibrosis pulmonar sin cambios. Corazón y grandes vasos mediastínicos sin variaciones. Adenopatías mediastínicas de hasta 11 mm subaórtica, y 14 mm subcarinal. Adenopatías hiliares bilaterales de hasta 14 mm. Estos ganglios estaban presentes en los estudios anteriores. Esófago de grosor conservado. Estructura ósea sin lesiones destructivas o infiltrativas. Quiste renal izquierdo.
Impresión: Aumento de las opacidades de relleno alveolar y vidrio esmerilado en el lóbulo inferior izquierdo lo que supone un compromiso inflamatorio infeccioso a este nivel. Nódulo pulmonar periférico superior izquierdo sin cambios. Dado los hallazgos en el lóbulo inferior izquierdo se sugiere controlar post-tratamiento. Adenopatías mediastínicas e hiliares bilaterales, presentes en estudios anteriores. Enfisema y fibrosis pulmonar.